Tomografía computada de tórax

Hallazgos:
Vía aérea principal permeable, con algunas secreciones en la tráquea distal y en el bronquio fuente derecho. Focos de condensación peribroncovasculares y periféricos bilaterales, de predominio en los segmentos anteriores de los lóbulos superiores. Leve enfisema paraseptal. Derrame pleural bilateral moderado, mayor a izquierda. Grandes vasos mediastínicos de calibre conservado. Corazón de tamaño normal. Placas de ateroma calcificadas parietales aórticas y en troncos supraaórticos. No se observa adenopatías mediastínicas. Signos de edema del tejido adiposo subcutáneo de la pared torácica. Sonda enteral avanzada a abdomen. Esqueleto torácico sin lesiones infiltrativas. Lesión focal hepática hipodensa de aspecto quístico de 18 mm. Clips metálicos gástricos.

Impresión diagnóstica:
Neumonía multifocal. Derrame pleural bilateral moderado. Ateromatosis aórtica.